Tomografía computada de tórax
Hallazgos: Arbol tráqueo bronquial principal de calibre conservado y permeable. Nodulos pulmonares calcificados bilaterales, asociados a tractos parenquimatosos densos de aspecto cicatricial. Los dos de mayor tamaño se ubican en el segmento ápicoposterior del lóbulo superior izquierdo y en el segmento apical del lóbulo inferior izquierdo, de 14 mm de diámetro, Tres nódulos sólidos menores a 4 mm. en el segmento ápico posterior del lóbulo superior izquierdo. Derrame pleural bilateral mayor a derecha. Condensación del segmento basal posterior del lóbulo inferior derecho probablemente de origen atelectásico secundario al derrame pleural. Engrosamientos septales bibasales. Aorta torácica elongada con algunas calcificaciones parietales, de calibre normal. Tronco arteria pulmonar y troncos arteriales supraaórticos de calibre normales. Corazón aumentado de tamaño, sin derrame pericárdico, con calcificaciones coronarias y a nivel del anillo aórtico. No se observan adenopatías mediastínicas.
Impresión: Nódulos calcificados bilaterales benignos. Pequeños nódulos solidos de naturaleza indeterminada en el lóbulo superior rzquierdo Derrame pleural bilateral mayor a derecha, asociado a septos engrosados, posiblemente como manifestación de falla cardiaca. Ateromatosis cálcica aórtica y coronaria.